Tomografía computada de tórax
Hallazgos: Drenaje Pigtail en espacio pleural izquierdo, en el receso inferolateral. No se observan signos de sangrado activo ni colecciones en la pared torácica. Ha disminuido el derrame pleural izquierdo, se mantiene el derrame a derecha, ambos de leve cuantía. No se identifican defectos de llene en el árbol arterial pulmonar sugerentes de trombos. Han disminuido los focos en vidrio esmerilado bilaterales pero se han definido áreas de condensación en el lóbulo superior derecho perihiliar y en la periferia del segmento superior del lóbulo inferior izquierdo. Resto del estudio sin cambios significativos.
Impresión: Examen sin evidencias de sangrado activo. Derrame pleura bilateral leve, con disminución del derrame pleural izquierdo. Disminución de los focos en vidrio esmerilado. Focos de condensación en lóbulo superior derecho y lóbulo inferior izquierdo. Resto sin cambios respecto a estudio previo.